Tomografía computada de tórax
Hallazgos: Se compara con tomografia del año 2007 y 2008. Se aprecia discreto aumento del compromiso reticular intralobulillar periférico asociado a bronquiolectasias por tracción, particularmente en los lóbulos inferiores y en la língula. No se observa panalización. Los pequeños nódulos pulmonares de los lóbulos inferiores no han variado significativamente de tamaño. Árbol tráqueo-bronquial principal permeable. Grandes vasos mediastínicos de trayecto y calibre normal. Placas calcificadas en las paredes aorticas. Linfonodos aumentados de tamaño en mediastino, sin cambios significativos. No se observa derrame pleural. Corazón de tamaño normal. Calcificaciones en el plano de la válvula aórtica. Han aparecido pequeñas calcificaciones en el anillo de la válvula mitral.
Impresión: Leve aumento del compromiso pulmonar intersticial con elementos de fibrosis. Nodulos pulmonares estables en tamaño.